Informe de TC de tórax
Hallazgos: Árbol traqueo-bronquial principal permeable. Pulmones adecuadamente insuflados, sin imágenes de condensación Pequeñas opacidades nodulares en vidrio esmerilado pulmonares derechas de hasta 4 mm, inespecíficas. Superficies pleurales y pericardio sin alteraciones. Corazón de tamaño normal. Placas ateromatosas calcificadas en arterias coronarias. Grandes vasos mediastínicos de trayecto y calibre normales. El tronco de la arteria pulmonar mide 22mm. Escasas calcificaciones parietales en la raíz aórtica, a nivel de los senos de Valsalva y en troncos supraaórticos. No se observan linfonodos mediastínicos aumentados de tamaño. Esqueleto torácico sin lesiones de aspecto agresivo. Fracturas costales derechas de aspecto antiguo.
Impresión diagnóstica: Ateromatosis coronaria, aórtica y de troncos supraaórticos.